Hallazgos: Árbol tráqueo-bronquial principal permeable. Grandes vasos mediastínicos de trayecto y calibre normal. Calcificación parietal en cayado aortico. Ambos campos pulmones presentan áreas de retículo intralobulillar, engrosamiento septal de predominio periférico subpleural, mayor hacia las bases, asociado a algunas pequeñas bronquiolectasias por tracción. No se identifica panalización. Areas de atrapamiento aéreo en LII. No hay variación significativa respecto de controles previos. Calcificaciones en vértice pulmonar derecho, asociado a bandas reticulares de aspecto cicatricial. Opacidad de 10 mm en segmento anterior del LSD. Opacidad satélite de 3 mm. Calcificación hiliar izquierda de 5 mm. Dos calcificaciones puntiformes de 1,5 mm en segmento basal posterior del LII. No se observa derrame pleural. No se observa linfonodos mediastínicos aumentados de tamaño. Corazón de tamaño normal.
Impresión: Enfermedad pulmonar difusa con elementos de fibrosis que pueden corresponder a neumonia por hipersensibilidad sin progresión significativa respecto a examen previo. Granulomas calcificados en apex derecho. Opacidad aplanada cisural derecha.